HALLAZGOS: Árbol traqueobronquial principal permeable. Grandes vasos mediastínicos de trayecto y calibre normal. Vía venosa subclavia izquierda insinuada en aurícula derecha. Pulmones bien insuflados, sin sombras de condensación ni nódulos. No se observa derrame pleural. No se observa linfonodos mediastínicos aumentados de tamaño. Corazón de tamaño normal.
IMPRESIÓN: Examen sin hallazgos patológicos.